Tomografía computada de tórax

Hallazgos:
Adecuado contraste de la arteria pulmonar y sus ramas, no se observaron defectos de llenado que sugieran trombos. Tronco de la arteria pulmonar de calibre normal. Corazón de tamaño normal, no se observa derrame pericárdico. No se identificó derrame pleural. Adenopatía subcarinal de 15 mm, sin variaciones significativas. Otros linfonodos mediastínicos de hasta 10 mm. El compromiso pulmonar similar en extensión, sin embargo, el vidrio esmerilado antes descrito ahora corresponden principalmente a focos de condensación, que afectan a todos los lóbulos pulmonares. No se observa neumotórax. El resto del examen sin cambios significativos.

Impresión:
Sin evidencias de tromboembolismo pulmonar. Aumento del compromiso pulmonar bilateral. Adenopatía subcarinal.